Informe de TC de tórax

Hallazgos:
Árbol traqueo-bronquial principal permeable. Grandes vasos mediastínicos de trayecto normal. Discreta dilatación de la aorta ascendente. Calcificaciones parietales aórticas. Pulmones bien insuflados, sin imágenes de condensación. Pequeños nodulos adosados a la cisura mayor a derecha, compatibles con linfonodos intrapulmonares. Dos nodulos solidos de 6 mm de diametro en el segmento basal lateral del lobulo inferior izquierdo. Nodulo periferico de 3 mm en el segmento apical del lobulo superior derecho. No se observa derrame pleural. No se observa linfonodos mediastínicos aumentados de tamaño. Corazón de tamaño normal. Granuloma calcificado esplénico.

Impresión diagnóstica:
Pequeños nodulos pulmonares de naturaleza indeterminada.